Informe de TC de tórax

Hallazgos:
Árbol traqueo-bronquial principal permeable. Pulmones adecuadamente insuflados, sin nódulos sospechosos. Focos parcheados bilaterales de opacidades en vidrio esmerilado de distribución periférica y predominio basal. Pequeña condensación basal derecha. No se identifica derrame pleural ni neumotórax. Corazón de tamaño normal. Superficie pericárdica sin alteraciones. Grandes vasos mediastínicos de trayecto y calibre normales. Ateromatosis calcificada aortocoronaria y de vasos supraaórticos. No se observan linfonodos mediastínicos ni axilares aumentados de tamaño. Esqueleto torácico sin lesiones infiltrativas ni traumáticas.

Impresión:
Hallazgos consistentes con neumonía multifocal, el patrón es típico de COVID-19.